Tomografía computada de tórax

Hallazgos:
Árbol traqueo-bronquial principal permeable. Pulmones sin imágenes de condensación ni nódulos sospechosos. Algunos pequeños nódulos pulmonares bilaterales calcificados, benignos. Mínimo enfisema centrolobulillar, sin cambios. Superficies pleurales y pericardio sin alteraciones. Corazón de tamaño normal. Menor calibre de la vena yugular interna derecha, lo que puede traducir secuelas de trombosis. Restantes vasos mediastínicos de trayecto y calibre normales. No se observa linfonodos mediastínicos ni hiliares aumentados de tamaño. Esqueleto torácico sin lesiones destructivas ni infiltrativas evidentes. Pequeño nódulo hipodenso tiroideo derecho de 7 mm.

Impresión diagnóstica:
Examen sin evidencias de diseminación torácica. Mínimo enfisema pulmonar. Pequeño nódulo tiroideo derecho.